TC de tórax
Hallazgos: Leve artefacto de movimiento respiratorio. Contraste adecuado de arteria pulmonar y ramas principales. No se observan defectos de llene sugerentes de trombos. Tronco de la arteria pulmonar de calibre normal. Corazón de tamaño conservado, con una relación VD-VI menor de 1. Aorta torácica de calibre normal y permeable. Linfonodos mediastínicos paraaórticos y retrocrurales derechos levemente aumentados de tamaño, sin cambios. Algunos linfonodos mediastínicos e hiliares calcificados. Vía aérea principal permeable. No se observa focos de condensación. Atelectasias subsegmentarias en el lóbulo inferior izquierdo y língula. Pequeños nódulos pulmonares bibasales sin cambios de tamño. Reservorio de quimioterapia en pared torácica anterior izquierda con catéter con extremo en vena cava superior, con una pequeña imagen hipodensa sugerente de trombo en su porción distal. Pequeña hernia hiatal por deslizamiento.
Impresión diagnóstica: Examen sin evidentes de tromboembolismo pulmonar. Pequeño trombo asociado a extremo distal del catéter. Linfonodos paraaórticos y retrocrurales derechos levemente aumentados de tamaño, sin cambios. Pequeños nódulos pulmonares bibasales sin variaciones.